Descripción de hallazgos: Vía aérea principal permeable, de calibre conservado. En la pared lateral izquierda de la tráquea se logra visualizar parcialmente un engrosamiento nodular que mide hasta 3 mm, ya descrito en estudios previos. Grandes vasos mediastínicos de trayecto y calibre conservados. Corazón de tamaño normal, sin derrame pericárdico. Condensación perihiliar derecha que se extiende a través de segmento lateral del lóbulo medio y del segmento basal anterior y superior del lóbulo inferior, que se asocia a bandas atelectásicas basales y subsegmentarias. La condensación posterior del lóbulo inferior ha disminuido significativamente y presenta densidad que en el estudio previo. Dos nódulos en vidrio esmerilado del lóbulo medio, el mayor de 4 mm y dos nódulos en vidrio esmerilado de 5 y 4 mm del lóbulo superior derecho, no visibles en estudio previo. Nódulo calcificado de lóbulo superior izquierdo de 5 mm. Bandas fibróticas con nódulos calcificados del ápice pulmonar izquierdo, sin cambios con respecto a examen previo. No hay derrame pleural n i neumotórax. No se identifican linfonodos mediastínicos aumentados de tamaño. Espondilosis dorsolumbar.
Impresión: Condensaciones basales con patrón migratorio, sospechoso de neumonia organizada, con resolución parcial del foco basal posterior derecho y con aparición de otros focos en el pulmón derecho. Opacidades nodulares del lóbulo superior y medio derechos, no visualizables en exámenes previos, que se sugiere controlar.